TOMOGRAFÍA COMPUTADA DE TÓRAX

HALLAZGOS:
Tráquea y bronquios permeables de calibre normal. En el segmento anterior del lóbulo superior izquierdo se observa un nódulo de 9 mm de diámetro, ovalado, de contorno bien definido, homogéneo. Con uso de contraste endovenoso, se observa captación significativa desde 73 UH hasta 115 UH. No se observan calcificaciones. No se visualizan otros nódulos ni focos de consolidación. Banda atelectásica subsegmentaria basal izquierda. Grandes vasos de configuración normal. Placas de ateromas calcificadas en el cayado aórtico. La aorta ascendente mide 3 cm, la descendente 2,2 cm y la arteria pulmonar principal 2,4cm. Corazón de tamaño normal. Linfonodos mediastínicos de tamaño normal. Quistes hepáticos, el mayor de ellos de 3,9 cm, ubicado en el lóbulo derecho.

IMPRESIÓN:
§ Nódulo pulmonar de 9 mm en el lóbulo superior izquierdo de naturaleza indeterminada. S